HALLAZGOS:
Examen técnicamente adecuado, con buena opacificación de la arteria pulmonar y sus ramas. Defectos de llene de ramas de la arteria pulmonar para el segmento apical del lóbulo superior derecho, para el lóbulo medio y rama segmentario del lóbulo inferior derecho, y de ramas para la língula, compatibles con trombos agudos. Tronco de la arteria pulmonar de 32 mm de diámetro. Cámaras cardiacas con relación VD/VI < 1. Cardiomegalia a expensas de cavidades izquierdas. Dilatación aneurismática de hasta 41 mm de la aorta ascendente. Restantes grandes vasos mediastínicos sin alteraciones. Adenopatías paratraqueales inferiores y subcarinales de hasta 12 mm. Derrame pleural bilateral leve, mayor a derecha. Sin derrame pericárdico. Árbol traqueo-bronquial principal permeable. Pulmones con atelectasia parcial del lóbulo inferior derecho y atelectasias subsegmentarias del lóbulo inferior izquierdo. Condensaciones con halo de vidrio esmerilado del segmento lateral del lóbulo medio y del segmento anterior del lóbulo inferior derecho. Esqueleto torácico sin lesiones traumáticas ni destructivas evidentes.

IMPRESIÓN DIAGNÓSTICA:
Tromboembolismo pulmonar agudo bilateral con signos de hipertensión pulmonar, sin sobrecarga del VD. Cardiomegalia. Condensaciones pulmonares parenquimatosas que pueden corresponder a áreas de infarto - hemorragia. Adenopatías mediastínicas. Derrame pleural bilateral de leve cuantía, mayor a derecha.